Informe de TC de tórax

Hallazgos:
Árbol traqueo-bronquial principal permeable. Ocupación de algunos bronquios subsegmentarios para los lóbulos inferiores. Atelectasias en región declive de ambos lóbulos inferiores, mayor a izquierda. No se observa derrame pleural ni pericárdico. Corazón de tamaño levemente aumentado. Grandes vasos mediastínicos de trayecto y calibre normales. Placas de ateroma calcificadas aorto coronarias. No se observan linfonodos mediastínicos aumentados de tamaño. Imagen osteolítica del séptimo arco costal izquierdo, de borde corticado, ¿secuelar? Leve depresión de las plataformas vertebrales superiores de las sexta y séptima vértebra dorsal, con discreto acuñamiento que sugiere fracturas compresivas, sin retropulsión del muro posterior.

Impresión:
Atelectasias subsegmentarias en región posterior de ambos lóbulos inferiores, mayor a izquierda. Ateromatosis aortocoronaria. Imagen osteolítica costal izquierda, posiblemente secuelar. Correlacionar con antecedentes clínicos. Fracturas vertebrales compresivas de T6 y T7, sin retropulsión del muro posterior.